Informe de TC de tórax

Hallazgos:
Árbol traqueo-bronquial principal permeable. Bronquio traqueal derecho como variante anatómica. Pulmones adecuadamente insuflados, sin imágenes de condensación ni nódulos sospechosos. Superficies pleurales y pericardio sin alteraciones. Corazón de tamaño normal. Grandes vasos mediastínicos de trayecto y calibre normales. No se observan linfonodos mediastínicos aumentados de tamaño. Esqueleto torácico sin lesiones traumáticas ni infiltrativas agresivas. Lesión esclerótica en cuerpo vertebral dorsal con el aspecto de foco de enostosis.

Impresión:
Examen sin evidencia de diseminación torácica.